Informe de TC de tórax

Descripción de hallazgos:
Tubo traqueal bien posicionado. Neumotórax derecho multiloculado, cuya extensión no ha variado de forma significativa con respecto a tomografía previa (30 de junio). Tubo pleural localizado sub pulmonar derecho, sin relación con el neumotórax, a izquierda no se observa neumotórax. No observo derrame pleural significativo. Extenso patrón de relleno alveolar asimétrico, con mayor compromiso del campo pulmonar derecho y predominio en las bases, acompañado focos centrolobulillares en vidrio esmerilado hacia lóbulo superior izquierdo, cuya extensión y densidad han aumentado levemente con respecto control previo. Vía venosa subclavia derecha con extremo distal en vena cava superior. Corazón de tamaño normal. Derrame pericárdico laminar. Calcificación moderada de la aorta y coronarias. Sonda enteral por esófago torácico con extremo distal a nivel del estómago. Las imágenes del abdomen superior muestran ascitis rodeando al hígado, edema en torno al páncreas y en las hojas del mesenterio, además de repermeabilización de la vena umbilical. Pequeñas imágenes serpinginosas en torno al esófago distal compatible con varices esofágicas. Incidentalmente se observa aumento de tamaño y disminución de la densidad de glándula tiroides.

Impresión:
Bocio difuso. Neumotórax loculado derecho. Patrón de relleno alveolar asimétrico multifocal compatible con neumonía multifocal. Signos de daño hepático crónico e hipertensión portal. Ateromatosis aortocoronaria.